TOMOGRAFÍA COMPUTADA DE TÓRAX

DESCRIPCIÓN DE HALLAZGOS:
Se logra adecuado contraste a nivel de arteria pulmonar y sus ramas segmentarias. No se identifican defectos de llene endoluminales compatibles con trombos. Arteria pulmonar de calibre normal, mide hasta 24 mm de diámetro máximo. La relación ventrículo derecho - ventrículo izquierdo es menor a 1 y no se observa desviación del tabique interventricular hacia la izquierda. Corazón de tamaño normal. Derrame pericárdico derecho, de leve mayor cuantia que examen previo. Grandes vasos mediastínicos de trayecto y calibre normales. Placas de ateroma parietales en aorta y troncos supraaórticos. Árbol tráqueo-bronquial principal permeable. En el segmento anterior del lóbulo superior derecho persiste una imagen nodular, sólida, de contornos espiculados, que mide aproximadamente 20 x 11 mm, sin cambios significativos respecto a examen previo. Nódulo sólido de 6 mm en segmento lingular inferior, sin cambios. En ambos campos pulmonares se observan opacidades reticulares y en vidrio esmerilado, de predominio basal y periférico, las que han aumentado respecto a examen previo. Bronquiectasias y bronquiolectasias por tracción, sin cambios. Leve derrame pleural derecho sin aumento significativo respecto a examen previo. Calcificaciones en la superficie pleural. Adenopatias pretraqueales y an ambos hilios, de hasta 15mm. Esófago aumentado de calibre, con contenido líquido-aéreo. Numerosas imágenes escleróticas en cuerpos vertebrales, cabezas humerales y esternón Reservorio de quimioterapia con catéter con extremo en vena cava superior.

IMPRESIÓN:
Examen sin evidencias de tromboembolismo pulmonar actual. Adenopatias pretraqueales y de ambos hilios. Nódulo sólido pulmonar derecho de aspecto neoplásico. Signos de enfermedad pulmonar difusa con elementos de fibrosis, que impresiona de mayor cuantia que en examen previo. Considerar sobreinfeccion. Derrame pericardico. Resto del examen sin cambios respecto a control previo.